Tomografía computada de tórax
Descripción de hallazgos: Vía aérea principal permeable. No se observa imágenes de condensación. Algunos nódulos pulmonares bilaterales de hasta 4 mm., que no han variado de tamaño respecto a exámenes previos. No se observa derrame pleural ni neumotórax. Grandes vasos mediastínicos de calibre conservado. Corazón de tamaño normal. Linfonodos mediastínicos de tamaño normal.
Impresión diagnóstica: Pequeños nódulos pulmonares bilaterales de naturaleza indeterminada, estables en tamaño respecto a exámenes previos.